TC de tórax
Descripción de hallazgos: Arbol tráqueo bronquial principal permeable. No hay focos de condensación. Nódulo de 6 mm en el segmento basal lateral del lóbulo inferior derecho. Al comparar con examen anterior no presenta cambios. En el pulmón derecho se observan otras dos opacidades nodulares de aspecto benigno uno en el ápice y otro en la base. Superficies pleurales y pericárdicas sin alteraciones. Corazón de tamaño normal. Grandes vasos mediastínicos de trayecto y calibre normal. Calcificaciones parietales en la aorta descendente. No se observa linfonodos mediastínicos aumentados de tamaño. Esqueleto torácico sin lesiones destructivas. Cambos post quirúrgicos de gastrectomía.
Impresión: Nódulo pulmonar derecho de naturaleza indeterminada, estable al comparar con examen previo.